Hallazgos:
Árbol traqueobronquial principal es permeable. Focos de relleno alveolar en el segmento lateral del lóbulo medio y segmentos anterior y posterior del lóbulo superior derecho. Áreas de vidrio esmerilado bilaterales mal definidas, de predominio en el lóbulo superior y medio derechos y en la língula. Atelectasia parcial del lóbulo inferior derecho asociada a bronquiectasias, de aspecto residual. Moderado - severo enfisemas centrolobulillar, con algunas bulas, las de mayor tamaño en los segmentos apicales de ambos lóbulos inferiores, de 2.6 centímetros a derecha y de 2.5 cm a izquierda. Calcificación parenquimatosa periférica en el segmento posterior del LSD, de aspecto cicatricial. Derrame pleural bilateral, más acentuado a derecha. Corazón de tamaño normal. No se observa derrame pericárdico. Grandes vasos mediastínicos permeables, de calibre conservado. Marcada Ateromatosis aorto-coronaria. No se observan adenopatías mediastínicas. No se observa lesiones óseas traumáticas ni destructivas en el esqueleto óseo visualizado. Desviación del claro plano coronal de la columna dorsal, con convexidad derecha. En cortes de abdomen se observa una lesión esplénica hipovascular de 7 mm y cicatrices renales bilaterales. Además se visualiza en el polo superior del riñón derecho dos lesiones cortical de aspecto quístico de 6 y 11 mm.

Impresión:
Focos de relleno alveolar en los lóbulos superior e inferior derechos asociado a áreas mal definidas de vidrio esmerilado, de probable origen inflamatorio - infeccioso. Derrame pleural bilateral. Moderado enfisema centrolobulillar Ateromatosis aorto-coronaria.